TC de tórax

Descripción de hallazgos:
Tráquea y bronquios principales permeables. Estructuras vasculares mediastínicas de trayecto y calibre normales. Ateromatosis cálcica en el arco aórtico y aorta descendente. Tronco de la arteria pulmonar de calibre normal. Corazón de tamaño normal. Pericardio fino. Calcificaciones en arterias coronarias. No se observa linfonodos hiliares ni mediastínicos aumentados de tamaño. Numerosos nódulos pulmonares bilaterales de diferentes tamaños y distribución al azar, los mayores de aproximadamente 13 mm de diámetro. Foco de condensación con componente atelectásico en el segmento anterior del lóbulo superior derecho, con agrupación y dilatación de estructuras bronquiales. Hacia distal presenta un componente parcialmente nodular. Sobrepasa le plano de la cisura menor y compromete parcialmente el segmento medial del lóbulo medio. Acentuación de la cifosis dorsal. Espondilosis dorsal moderada. Pequeños nódulos hipodensos en ambas glándulas SSRR, con aspecto de adenomas.

Impresión:
Nódulos pulmonares bilaterales compatibles con metástasis. Foco de condensación con características de atelectasia cicatricial del segmento anterior de lóbulo superior derecho, con componente nodular hacia distal ¿1io pulmonar ? Ateromatosis aórtica y coronaria.